Tomografía computada de tórax

Hallazgos:
Árbol tráqueo-bronquial principal permeable. Grandes vasos mediastínicos de trayecto y calibre normal. Pulmones bien insuflados, sin sombras de condensación . Fina banda atelectásica en el lobulo superior derecho y algunas opacidades focales en vidrio esmerilado, cuya naturaleza no es posible precisar. Nódulo calcificado de 3 mm en el segmento apical del lobulo superior derecho. No se observa derrame pleural. Linfonodo ovoideo de 14 mm en el espacio prevascular No se observan otros linfonodos mediastínicos aumentados de tamaño. Corazón de tamaño normal. Reservorio de quimioterapia en región supraclavicular izquierda con su extremo distal en vena subclavia ipsilateral

Impresión:
Control de cáncer gástrico con presencia de adenopatía prevascular probablemente de origen secundario.